Informe de TC de tórax

Descripción de hallazgos:
Vía aérea principal permeable. Ha disminuido de tamaño foco de condensación peribroncovascular del lóbulo superior izquierdo, que determina leve disminución de volumen de dicho lóbulo; aún no es evaluable del parénquima donde se encontraba el nódulo descrito en 2017. No han aparecido otros nódulos mayores de 5 mm. Persiste enfermedad pulmonar difusa caracterizada por opacidades en vidrio esmerilado parcheadas bilaterales y fino retículo subpleural, permanece estable. No se observa panalización. Grandes vasos mediastínicos permeables. Aumento de calibre del tronco de la arteria pulmonar, mide 32 mm. Placas de ateroma parcialmente calcificadas parietales en la aorta. Corazón de tamaño normal. Calcificaciones en arterias coronarias. No se observa derrame pericárdico. No se observa adenopatías mediastínicas. Reservorio de quimioterapia en región pectoral derecha, con extremo distal de catéter en vena cava superior. No se observa lesiones óseas infiltrativas.

Impresión diagnóstica:
Disminución de tamaño de foco condensación peribroncovascular del lóbulo superior izquierdo. Enfermedad pulmonar difusa con algunos elementos de fibrosis, estable. Ateromatosis aortocoronaria. Leve dilatación del tronco arteria pulmonar.